Tomografía computada de tórax
Hallazgos: Adquisición limitada por artefacto de movimiento respiratorio y barrido en espiración. Vía aérea principal permeable. Engrosamiento difuso de las paredes bronquiales. Opacidades en vidrio esmerilado bilaterales que impresionan hipoventilatorias, sin embargo, destaca un foco de vidrio esmerilado en los segmentos apical y posterior del lóbulo superior derecho, de mayor densidad que el resto. No se observa condensaciones ni nódulos sospechosos. Derrame pleural derecho moderado con densidad mayor que el agua, en promedio de 30 UH. No se observa neumotórax. Grandes vasos mediastínicos de calibre normal. Defectos de llene centrales en la arteria pulmonar derecha que se extienden a las ramas lobares, segmentarias y subsegmentarias, compatibles con trombos. Placas de ateroma parcialmente calcificadas aórticas. Cámaras cardíacas de tamaño conservado. No se observa derrame pericárdico. No se observa adenopatías mediastínicas, hiliares ni axilares. Cálculos calcificados en el lumen vesicular. Dilatación de pelvis renal y la primera porción del uréter a izquierda. Porciones visibles del esqueleto sin lesiones destructivas.
Impresión: Leve a moderado hemotórax derecho. Tromboembolismo pulmonar lobar derecho de aspecto agudo, sin signos de sobrecarga ventricular derecha. Foco de vidrio esmerilado del lóbulo superior derecho, que puede corresponder a hemorragia alveolar. Ateromatosis aórtica. Colelitiasis.